Hallazgos: Árbol traqueo-bronquial principal permeable. Pulmones sin imágenes de condensación ni nódulos mayores de 4 mm. Superficies pleurales y pericardio sin alteraciones. Corazón de tamaño normal. Grandes vasos mediastínicos de calibre normales. Arteria vertebral derecha hipoplásica. Linfonodos mediastínicos subcarinales de hasta 10 mm, periesofágicos de hasta 6 mm y paracardiaco derecho de 6 mm en sus diámetros menores. Engrosamiento parietal concéntrico del esófago distal-unión gastro esofágica, que se extiende a través de la curvatura menor hasta el cuerpo gástrico. Esqueleto torácico sin lesiones traumáticas ni infiltrativas evidentes.
Impresión diagnóstica: Engrosamiento parietal del esófago distal y gástrico de aspecto neoplásico.